Tomografía computada de tórax

Descripción de hallazgos:
En el mediastino anterior aun es visible una imagen de forma irregular, ubicado en el tejido adiposo anterior a la aorta ascendente, la que mide aproximadamente 18 x 17 mm de diámetros principales, presenta una alta densidad espontánea (60 UH) y capta intensamente el medio de contraste hasta aproximadamente 120 UH, en su aspecto lateral derecho aun es visible una pequeña área quística, su límite con el tejido adiposo adyacente es neto, sin invasión de las estructuras adyacentes. No observo adenopatías mediastínicas. Corazón y vasos mediastínicos de trayecto y calibre normal. Persisten sin cambios los pequeños nódulos pulmonares en lóbulo medio y língula, con características de linfonodos. No se han hecho evidentes nuevos nódulos pulmonares. No hay derrame pleural o pericárdico. No se observan lesiones óseas destructivas.

Impresión:
Lesión nodular del mediastino anterior, que no ha experimentado variaciones significativas respecto a examen previo, plantea como principales diagnósticos diferenciales una lesión de origen tímico vs tejido tiroideo ectópico (esto por su alta densidad espontánea). Eventualmente complementar estudio con Cintigrafía con yodo.